TC de tórax
Hallazgos: Perforación gástrica contenida, cáncer gástrico, aumento de parámetros inflamatorios. Se compara con tomografía del 3 de abril de 1019. Hemos. Vía aérea principal permeable. Ha aparecido focos periféricos de vidrio esmerilado en el lóbulo superior derecho. Derrame pleural leve izquierdo, no evidente en estudio previo. Grandes vasos mediastínicos permeables. Las adenopatías del hilio derecho comprimen las ramas lobares de la arteria pulmonar. Enfisema partes blandas en la región dorsolumbar derecha. No se observa neumomediastino ni neumotórax. El resto del estudio no presenta cambios significativos.
Impresión diagnóstica: Focos de vidrio esmerilado en el lóbulo superior derecho, que puede ser de origen inflamatorio o hemorrágico. Leve derrame pleural izquierdo.